TC DE TÓRAX
HALLAZGOS: Árbol traqueo bronquial principal permeable. Engrosamiento difuso de las paredes bronquiales. No se observa imágenes de condensación ni nódulos sospechosos. Extenso enfisema paraseptal y centrolobulillar, asociado a bulas de predominio de los lóbulos superiores de hasta 9 cm. Opacidades reticulares subpleurales con bronquiolectasias por tracción, sin panalización, de predominio en lóbulos medio e inferior derecho. Pequeño nódulos calcificados periféricos bibasales de 4 mm. Superficies pleurales sin alteraciones. Corazón de tamaño aumentado, con relación VD/VI >1. Leve derrame pericárdico. Tronco de la arteria pulmonar dilatado, mide hasta 35 mm. Aorta de trayecto y calibre normales, con placas de ateroma parcialmente calcificadas. Placas de ateroma calcificadas de arterias coronarias, subclavia izquierda y tronco braquiocefálico derecho. Linfonodos mediastínicos de hasta 11 mm. Linfonodos hiliares bilaterales de 12 mm. Esqueleto torácico sin lesiones traumáticas ni infiltrativas evidentes. Gran hernia hiatal con ascenso del estómago a la cavidad torácica. Imágenes hipodensas renales bilaterales, sugerentes de quistes. Calcificaciones en el seno renal izquierdo hasta 4 mm.
IMPRESIÓN DIAGNÓSTICA: Enfisema pulmonar buloso severo asociado a elementos de fibrosis pulmonar. Gran hernia hiatal. Signos de hipertensión pulmonar. Leve derrame pericárdico. Adenopatías mediastínicas e hiliares. Ateromatosis aórtica, coronaria y de troncos supraaórticos. Quistes renales bilaterales y nefrolitiasis izquierda no obstructiva.